Tomografía computada de tórax
Hallazgos: La arteria pulmonar se encuentra adecuada contrastada y presenta calibre normal, mide 23 mm. No se observan defectos de llene sugerentes de tromboembolismo pulmonar. Aorta de calibre normal. Leve aumento de tamaño cardíaco. Atelectasias subsegmentarias bibasales asociado a derrame laminar bilateral. No se observa focos de condensación ni signos de neumotórax. Adenopatía de 12 mm en ventana aortopulmonar. No se observan otras adenopatías mediastínicas ni hiliares. Pequeña banda atelectásica en lóbulo superior derecho.
Impresión: Examen sin signos sugerentes de tromboembolismo pulmonar. Atelectasias subsegmentarias bilaterales asociado a derrame laminar bilateral.